Informe de TC de tórax
Hallazgos: Vía aérea tráqueo bronquial principal permeable. Traqueocele póstero-lateral derecho de 9 mm. Engrosamiento de las paredes bronquiales principales y segmentarias. Pulmones adecuadamente insuflados. Leve enfisema paraseptal de predominio hacia los lóbulos superiores. Compromiso parenquimatoso difuso caracterizado zonas parchadas de vidrio esmerilado, con mayor compromiso hacia lóbulos inferiores, con porciones de atrapamiento aéreo en adquisición espirativa. No se observan áreas de panal, ni nódulos pulmonares mayores de 4 mm. Corazón de tamaño normal. Grandes vasos mediastínicos de calibre y trayecto conservado. Ateromatosis aorto coronaria calcificada. No se observa linfonodos mediastínicos mayores de 10 mm de diámetro menor.
Impresión diagnóstica: El compromiso pulmonar plantea enfermedad pulmonar intersticial asociada al tabaco, con patrón de neumonía intersticial descamativa. Parece menos probable un cuadro inflamatorio-infeccioso. Enfisema pulmonar leve.